TC de tórax

Hallazgos:
Árbol tráqueo - bronquial principal permeable. Grandes vasos mediastínicos de trayecto y calibre conservado. Ateromatosis aórtica, de vasos supraaórticos y coronarias. Nódulo de bordes bien definidos, ovalado, que mide 9 mm, en el segmento basal lateral del lóbulo inferior derecho (imagen 279), sin cambios significativos. No se identifica otros nódulos pulmonares sospechosos. No se observa derrame pleural. Mínima cantidad de líquido pericárdico, sin cambios. No se identifica adenopatías mediastínicas. Corazón de tamaño conservado. Reservorio de quimioterapia en la región pectoral derecha, con catéter cuyo extremo distal se ubica en vena cava superior. No se observa lesiones óseas torácicas traumáticas ni destructivas Pequeña hernia hiatal por deslizamiento.

Impresión:
Nódulo pulmonar basal derecho, de similares características. Resto del examen sin cambios significativos